TC de tórax
Hallazgos: Corazón y vasos del mediastino de calibre y trayecto normales, no hay adenopatías mediastínica hiliares ni supra claviculares. Superficies pleurales normales, sin evidencias de derrame. Pulmones adecuadamente expandidos, sin áreas de consolidación ni bronquiolitis, tampoco observo lesiones pulmonares cavitadas.
Impresión diagnóstica: Tomografía computada de tórax sin hallazgos de significado patológico.